TC DE TÓRAX

HALLAZGOS:
Árbol traqueo-bronquial principal permeable. Discreto engrosamiento bronquial difuso. Pulmones sin imágenes de condensación. Nódulos pulmonares sólidos menores de 4 mm, sin cambios. Algunos de estos nódulos subpleurales o poligonales, en el LSD y en el segmento anterior del LSI, con aspecto de linfonodos intrapulmonares. No han aparecido nuevos nódulos. Tenues opacidades subpleurales en el aspecto posterior del LSD y otras bandas de aspecto atelectásico en base pulmonar derecha. Superficies pleurales y pericardio sin alteraciones. Corazón de tamaño normal. Aorta torácica de calibre normal. Tronco de la arteria pulmonar de calibre normal, mide 22 mm. La rama derecha pulmonar alcanza un diámetro de 28 mm. No se observan linfonodos mediastínicos o hiliares aumentados de tamaño ni con calcificaciones. Cambios degenerativos en columna dorsal, con hundimiento de la plataforma superior del cuerpo vertebral de T8. Aumento difuso del tamaño de la glándula tiroides, con un pequeño nódulo izquierdo de 5 mm. Calcificación puntiforme hepática y esplénica con aspecto de granulomas. Lesión hipodensa en lóbulo hepático derecho de 7mm, no caracterizable en este estudio. Clips quirúrgicos de colecistectomía en lecho vesicular y dilatación de la vía biliar extrahepática que alcanza los 16mm. Porción visible del conducto pancreático principal proximal de 3mm, parcialmente evaluable en este examen.

IMPRESIÓN:
Nódulos pulmonares inespecíficos, sin cambios. Bocio. Colecistectomía y dilatación de la vía biliar extrahepática. Pequeña lesión hipodensa hepática derecha, no caracterizable. Granulomas hepáticos y esplénicos.